Informe de TC de tórax

Hallazgos:
Tráquea y bronquios permeables, de calibre conservado. Nódulos pulmonares bilaterales compatibles con implantes secundarios que miden entre 3 y 6 mm. de diámetro, que estaban presentes en el estudio anterior y no presentan cambios. Bandas lineales de aspecto residual en la base izquierda. No se observan focos de condensación. Superficies pleurales normales. Grandes vasos de trayecto y calibre normal. Corazón de tamaño normal. Pericardio sin alteraciones. Linfonodos hiliares y mediastínicos de tamaño normal.

Impresión diagnóstica:
Nódulos pulmonares estables al comparar con estudio del año 2010.